Informe de TC de tórax

Descripción de hallazgos:
Los pequeños nódulos pulmonares del lóbulo medio, lóbulo inferior derecho y lìngula no han variado de tamaño. No han aparecido nuevos nódulos pulmonares. No se observa linfonodos mediastínicos aumentados de tamaño. Estructuras vasculares mediastínicas sin alteraciones. Arbol traqueobronquial principal permeable. Cámaras cardíacas de tamaño normal.

Impresión:
Control de pequeños nódulos pulmonares sin cambios de tamaño en dos años de seguimiento.